Informe de TC de tórax

Antecedentes clínicos de caido de altura. Hallazgos. Tráquea y bronquios de calibre normal, permeables. Secreciones traqueobronquiales. Opacidades por decúbito en ambas áreas dependientes. Algunas bandas atelectásicas subsegmentarias en língula y en ambos lóbulos inferiores. No se identifican áreas de condensación. Quistes enfisematoso aislado lóbulo superior derecho y discreto enfisema paraseptal. No hay evidencias de derrame pleural ni neumotórax. Corazón de tamaño normal. Infarto en pared inferolateral ventricular izquierdo, con miocardio hipodenso adelgazado. Calcificaciones en arterias coronarias. Arteria pulmonar de calibre normal. Aorta de calibre normal, elongada, con pequeñas placas de ateroma en las paredes. No se identifican lesiones en la pared Tronco vasculares supraaórticos de calibre normales. No se observan hematomas mediastínicos. No hay evidencias de adenopatías. No se identifican lesiones óseas de la columna dorsal. Fractura flexo compresiva cuerpo vertebral L1 mejor descrita en TC de columna.

Impresión:
Trazas de enfisema pulmonar. Ateromatosis aortocoronaria. Cicatriz de infarto ventricular izquierdo.